Descripción de hallazgos:
Árbol traqueo-bronquial principal permeable. Algunas atelectasias subsegmentarias basales izquierdas. No se observa imágenes de condensación ni nódulos sospechosos. Superficies pleurales y pericardio sin alteraciones. Corazón de tamaño normal. Grandes vasos mediastínicos de trayecto y calibre normales. No se observan linfonodos mediastínicos aumentados de tamaño. Esqueleto torácico sin lesiones traumáticas ni infiltrativas evidentes. Tiroides aumentada de tamaño, con múltiples nódulos bilaterales y algunas calcificaciones.

Impresión diagnóstica:
Examen sin hallazgos de diseminación intratoracica. Bocio multinodular. Atelectasias subsegmentarias izquierdas.